Informe de TC de tórax
Hallazgos: Traquea y bronquios principales permeables. Suturas metálicas en segmento lingular inferior, segmento anterior del lóbulo superior izquierdo, lóbulo superior derecho, lóbulo medio . Condensación en forma de huso englobando la sutura metálica del lóbulo superior derecho y las estructuras bronquiales vecinas. Nódulos de base pleural en la base izquierda, el mayor de 14 mm. Nódulo pericárdico izquierdo de 12 mm con pequeñas calcificaciones en su espesor. Aumento de calibre focal de estructuras vasculares en el segmento apicoposterior del lóbulo superior izquierdo. Resección parcial de la 8 y 9 costilla derecha. Derrame pleural laminar a derecha. No se observa linfonodos mediastínicos aumentados de tamaño.
Impresión: Engrosamientos nodulares pleurales y pericárdico sospechosos de implantes secundarios. El aumento de calibre focal de estructuras vasculares en el lobulo superior izquierdo puede corresponder a implantes secundarios intravasculares. No es posible precisar si la condensación que engloba la sutura metálica del LSD corresponde a cambios postquirúrgicos o recidiva local.